TC DE TÓRAX
HALLAZGOS: Árbol tráqueo-bronquial principal permeable. Pulmones bien insuflados, sin imágenes de condensación. Nódulos de 4 y 8 mm en la periferia del segmento apico-posterior de LSI, con calcificaciones gruesas y algunas opacidades lineales de aspecto residual. No se observa derrame pleural. No se observa linfonodos mediastínicos aumentados de tamaño. Grandes vasos mediastínicos de trayecto y calibre normal. Corazón de tamaño normal. Pericardio sin alteraciones. Esqueleto torácico sin lesiones destructivas.
IMPRESIÓN: Opacidades lineales y nodulares calcificadas en el LSI, de aspecto residual, probablemente en contexto de diagnostico de referencia.